TC de tórax

Hallazgos:
Árbol traqueo-bronquial principal permeable con algunas secreciones en tercio distal de la tráquea. No se observa imágenes de condensación. Pequeño opacidad nodular en vidrio esmerilado de 6 mm en el segmento basal posterior del lóbulo inferior derecho, visualizado parcialmente en estudio previo, que impresiona sin variación significativa de tamaño. Superficies pleurales y pericardio sin alteraciones. Corazón de tamaño normal. Grandes vasos mediastínicos de calibre y trayecto conservados. No se identifican linfonodos mediastínicos ni hiliares mayores de 10mm. No se observa lesiones óseas infiltrativas ni destructivas evidentes en el esqueleto torácico.

Impresión:
Pequeño nódulo subsólido basal derecho, indeterminado, sin cambio significativo de tamaño.